Hallazgos:
Árbol traqueo-bronquial principal permeable. No se observa focos de condensación. Pequeños nódulos sólidos de entre 2 y 3 mm, en los segmentos apical del lóbulo superior derecho (imagen 41 y 48) y en el segmento basal lateral del lóbulo inferior derecho (imagen 224), sin cambios de tamaño. No han aparecido nuevos nódulos. Superficies pleurales y pericardio sin alteraciones. Corazón de tamaño normal. Grandes vasos mediastínicos de calibre conservado. No se observan linfonodos mediastínicos mayores de 10 mm. Las adenopatías retrocrurales y periesofágica izquierda han disminuido de tamaño, actualmente no miden más de 5 mm. Esqueleto torácico sin lesiones infiltrativas.

Impresión:
Control de CA testicular. Nódulos pulmonares derechos, sin cambios. Disminución del tamaño de las adenopatías retrocrurales y periesofágica.